Tomografía computada de tórax

Descripción de hallazgos:
Árbol tráqueo bronquial principal permeable. No se observa focos de condensación. Atelectasias subsegmentarias lingulares y basales izquierdas. Tenues opacidades en vidrio esmerilado peribroncovasculares en la língula. No se observa nódulos de aspecto sospechoso. Corazón de tamaño normal. No se observa engrosamiento ni derrame pericárdico. Grandes vasos mediastínicos de calibre y trayecto conservados. No se observa linfonodos mediastínicos ni hiliares aumentados de tamaño. No se observa engrosamiento ni derrame pleural. No se observa lesiones óseas traumáticas ni destructivas en el esqueleto torácico.

Impresión diagnóstica:
Tenue opacidad en vidrio esmerilado lingular, pudiera ser de origen inflamatorio.